Informe de TC de tórax

Antecedentes:
Infarto al miocardio. Enfermedad de tres vasos. Examen preoperatorio.

Descripción de hallazgos:
Tráquea y bronquios permeables. No se observan focos de condensación ni nódulos mayores de 5 mm. Leve derrame pleural bilateral y atelectasia pasiva adyacente. Aorta torácica trayecto y calibre conservado. Arteria pulmonar de calibre normal. Escasas placas de calcio en la aorta. Calcificaciones en arterias coronarias. En la aorta ascendente no se observan placas de calcio. Corazón de tamaño normal. La distancia mínima de la pared del VD al esternón es de 17 mm. Leve derrame pericárdico. Linfonodos hiliares y mediastínicos sin alteraciones. Estructura ósea sin lesiones.

Impresión:
Leve derrame pleural bilateral. Leve derrame pericárdico. Aterosclerosis aórtica y coronaria.